Hallazgos: Árbol tráqueo-bronquial principal permeable. Parénquima de estructura normal, sin imágenes de condensación ni nódulos sospechosos. No se observa derrame pleural. Calcificaciones parietales aórticas y en arterias coronarias. Aumento de calibre del tronco de la arteria pulmonar, mide 34 mm. Grandes vasos mediastínicos de trayecto y calibre normal. No se observa linfonodos mediastínicos aumentados de tamaño. Corazón aumentado de tamaño. Osteopenia y cambios degenerativos articulares.
Impresión: Examen sin hallazgos sugerentes de neoplasia pulmonar. Cardiomegalia. Aumento e calibre del tronco de la arteria pulmonar. Aterosclerosis aórtica.